TC de tórax
Hallazgos: Árbol traqueo-bronquial principal permeable. Presencia de opacidades centrolobulillares con halo en vidrio esmerilado distribuidas en el pulmón izquierdo, con predominio perihiliar, que confluyen hacia el segmento lingular conformando un foco de condensación. Pequeño foco de rellleno alveolar en el segmento anterior del LSD. Engrosamiento septal de ambas bases pulmonares, asociado a la presencia de opacidades en vidrio esmerilado, mayor hacia las áreas de declive, discreto engrosamiento peribronquial, y leve derrame pleural bilateral, mayor a izquierda, compatibles con leve congestión pulmonar. Corazón aumentado de tamaño. No se observa derrame pericárdico. Grandes vasos mediastinicos de trayecto y calibre normales. Adenopatías hiliares bilaterales, paratraqueales derechas, subcarinales, subaaorticas y paraaorticas, estas últimas de hasta 33 mm Esqueleto torácico sin lesiones óseas destructivas. Bazo aumentado de tamaño hasta 16 cm en su eje anteroposterior.
Impresión: Opacidades centrolobulillares izquierdas de predominio perihiliar, asociado a foco de condensación lingular, que pudieran corresponder a una hemorragia alveolar, sin poder descartar compromiso infeccioso. Correlacionar con antecedentes clínicos y laboratorio. Pequeño foco de relleno alveolar del LSD. Signos de leve congestión pulmonar. Adenopatías hiliares y mediastinicas bilaterales. Esplenomegalia.